Hallazgos: Adecuado contraste de la arteria pulmonar y sus ramas, no se observaron trombos. Tronco arterial pulmonar de calibre normal. Corazón de tamaño normal, con aumento de grosor de la pared del VI, leve a moderado derrame pericárdico en el receso superior. Reemplazo valvular aórtico y de aorta ascendente. No se observa colecciones periprotésicas. Extensa ateromatosis coronaria, by-pass aorto - coronario izquierdo. Aorta torácica con placas de ateroma parietales parcialmente calcificadas. Troncos supraaórticos permeables. Líquido pleural laminar bilateral y neumotórax laminar derecho residual. No se observaron adenopatías ni colecciones en mediastino. Mínima cantidad de líquido mediastínico anterior y algunas burbujas de gas aisladas, en contexto post operatorio. Electrodos epicárdicos. Vía aérea principal permeable. Condensaciones y bandas pleuroparenquimatosas apicales bilaterales retráctiles, de aspecto cicatricial. Leve enfisema pulmonar paraseptal. Atelectasias segmentarias en lóbulos inferiores.. Sin lesiones óseas de aspecto agresivo. Esternotomía media sin dehiscencias, con alambres bien alineados y continuos. Nódulo hipodenso exofítico renal izquierdo, posiblemente quiste.
Impresión diagnóstica: Sin evidencias de tromboembolismo pulmonar. Leve a moderado derrame pericárdico y cambios de aspecto postquirúrgico mediastínicos. Ateromatosis aortocoronaria. Mínimo derrame pleural bilateral. Enfisema pulmonar.